HALLAZGOS:
Examen técnicamente adecuado, con buena opacificación de la arteria pulmonar y sus ramas. No se observan defectos de llene en el árbol arterial pulmonar compatibles con trombos. Tronco de la arteria pulmonar de 25 mm de diámetro. Resto de los grandes vasos mediastínicos de calibre normal. Ateromatosis aórtica, coronaria y de vasos supraaórticos. Cámaras cardiacas de tamaño conservado, con relación VD/VI < 1. Sin derrame pericárdico. No se observan adenopatías mediastínicas. Vía aérea central permeable. En el parénquima pulmonar se identifican áreas de vidrio esmerilado de predominio periférico en todos los lóbulos pulmonares con engrosamiento inter e intralobulillar (patrón de empedrado) y escasos focos de condensación periféricos en lóbulo superior e inferior derechos en lóbulo inferior izquierdo. No se identifican derrame pleural ni neumotórax. Esqueleto torácico sin lesiones de aspecto agresivo. Incurvación escoliótica de convexidad derecha. Acuñamiento vertebral del cuerpo de L1. Nódulo tiroideo en istmo de 5 mm, parcialmente calcificado.

IMPRESIÓN DIAGNÓSTICA:
Examen sin evidencias de tromboembolismo pulmonar. Neumonía multifocal con patrón altamente sugerentes de COVID-19. Ateromatosis aórtica, coronaria y de vasos supraaórticos. Nódulo parcialmente calcificado del istmo tiroideo, sugiere estudio dirigido de forma diferida.